Descripción de hallazgos: Árbol traqueo-bronquial principal permeable. Pulmones adecuadamente insuflados, sin imágenes de condensación. Nódulo sólido de 3 mm en segmento anterior del lóbulo superior izquierdo (imagen 184) y otro del mismo tamaño adyacente a la cisura menor, ambos sin cambios. Superficies pleurales y pericardio sin alteraciones. Corazón de tamaño normal. Calcificaciones de las arterias coronarias y del arco aórtico. Grandes vasos mediastínicos de trayecto y calibre normales. No se observa linfonodos mediastínicos aumentados de tamaño. No se observa lesiones óseas destructivas.
Impresión: Pequeños nódulos pulmonares bilaterales, estables. Ateromatosis aortocoronaria.